HALLAZGOS:
El tronco de la arteria pulmonar es de calibre normal (2.4 cm.). Se observa permeabilidad del tronco, ramas principales y lobares en forma bilateral y la mayor parte de las ramas segmentarias, sin embargo hay un defecto neto de llene en la rama basal y medial del lóbulo inferior izquierdo. Tráquea y bronquios principales permeables, tubo traqueal con su extremo insinuado en el bronquio fuente derecho, existe oclusión completa por material hipodenso del bronquio lobar inferior izquierdo y parcial del lobar inferior derecho. Extensos focos de consolidación parenquimatosa con “broncograma mucoso” que comprometen todos los segmentos basales de ambos lóbulos inferiores. El parénquima aireado muestra leve enfisema de distribución centro lobulillar y aumento difuso de la densidad en “vidrio esmerilado” tenue. Banda atelectásica lingular inferior. Aorta torácica de calibre normal con discreta calcificación parietal. Corazón de tamaño levemente aumentado por un incremento en el diámetro del ventrículo izquierdo que alcanza 5 cm., el ventrículo derecho se ve de calibre normal. No hay derrame pleural. No observo derrame pericárdico. Sonda enteral por esófago torácico con extremo distal dirigido al abdomen. Vía venosa central subclavia derecha con su extremo distal en la vena cava superior.

IMPRESIÓN:
Pequeño tromboembolismo de rama segmentaria del lóbulo inferior izquierdo sin signos de hipertensión pulmonar ni sobre carga del ventrículo derecho. Oclusión total del bronquio lobar inferior izquierdo y parcial del inferior derecho por material hipodenso sugerente de tapón mucoso. Extensas consolidaciones de ambos lóbulos inferiores. Leve dilatación del ventrículo izquierdo. Tubo traqueal insinuado en bronquio fuente derecho.